Hallazgos: Vía aérea principal permeable. No se observa focos de condensación ni nódulos pulmonares. No se observa derrame pleural. Superficie pleural lisa. Grandes vasos mediastínicos permeables y de calibre normal. Corazón de tamaño conservado. No se observa derrame pericárdico. No se identifica adenopatías según criterio de tamaño. Linfonodo calcificado axilar izquierdo. Esqueleto torácico sin lesiones traumáticas o destructivas.
Impresión diagnóstica: Sin evidencias de diseminación secundaria.